Informe de TC de tórax

Descripción de hallazgos:
Árbol traqueobronquial principal permeable. Grandes vasos mediastínicos de trayecto y calibre normal. Los nódulos pulmonares descritos en TC previa se encuentran sin cambios en este control. Se identifica otros tres nódulos menores de 4 mm de diámetro en el lobulo superior derecho. En el análisis retrospectivo, estos nódulos ya estaban presentes, pero de menor tamaño. No se observa derrame pleural ni pericárdico. No se observa linfonodos mediastínicos aumentados de tamaño. Corazón de tamaño normal. Catéter de quimioterapia en vena cava superior.

Impresión:
Nódulos pulmonares bilaterales. Los de mayor tamaño se observan estables en tamaño. Los nódulos menores de 4 mm han experimentado discreto aumento.